TC de tórax

Hallazgos:
Tráquea y bronquios principales permeables, de calibre normal. Extensas opacidades en vidrio esmerilado de predominio periférico, algunas peribroncovasculares que comprometen todos los lóbulos pulmonares, con focos condensantes hacia el aspecto posterior de lóbulos inferiores mayor a derecha. Algunos de ellos se asocian a engrosamiento septal dando aspecto de empedrado. Afectan entre 40-50% del parénquima. No se aprecia derrame pleural significativo ni pericárdico. Corazón de tamaño normal. Tronco de la arteria pulmonar de 28 mm de diámetro. Grandes vasos mediastínicos de calibre y trayecto conservados. Calcificación del plano valvular aórtico. Ateromatosis cálcica aórtica. Linfonodos mediastínicos menores de 10 mm. Esqueleto torácico sin lesiones infiltrativas evidentes.

Impresión:
Hallazgos descritos altamente sugerentes de Neumonía Covid 19.